TC DE TÓRAX
DESCRIPCIÓN DE HALLAZGOS: Examen limitado por artefacto movimiento. En estas condiciones: Vía aérea principal permeable. Enfermedad pulmonar difusa con elemento de fibrosis, con leve mayor extensión de las bronquiectasias y bronquiolectasias por tracción, de predominio en lóbulos superiores, língula y lóbulo medio, con imágenes de panal principalmente en segmento apical del lóbulo superior derecho. Además, se observa discreta progresión del compromiso peribroncovascular, agregándose múltiples opacidades en vidrio esmerilado bilaterales de distribución parcheada, en ambos lóbulos superiores, lóbulo medio y ambas bases pulmonares, algunas de éstas parcialmente confluentes, asociadas a imágenes de condensación en los segmentos superiores y basales posteriores de los lóbulos inferiores. No se observan variaciones significativas en el número y tamaño de los quistes pulmonares bilaterales. No se observa derrame pleural ni pericárdico. Corazón de tamaño normal. Grandes vasos mediastínicos de trayecto y calibre normales. Ateromatosis calcificada aortica. Leve aumento de tamaño de las adenopatías mediastínicas conocidas. Esqueleto torácico sin lesiones traumáticas ni infiltrativas evidentes. Espondilosis dorsal sin variaciones. Hernia hiatal por deslizamiento sin signos de complicación.
IMPRESIÓN: Enfermedad pulmonar difusa bilateral, con elementos de fibrosis y signos de leve progresión respecto a estudio previo, asociada a opacidades en vidrio esmerilado bilaterales e imágenes de condensación en ambas bases pulmonares, sugerentes de exacerbación. Ateromatosis aórtica calcificada. Hernia hiatal por deslizamiento, sin signos de complicación ni variaciones significativas.